Tomografía computada de tórax

Hallazgos:
Árbol traqueo bronquial principal permeable. Numerosas lesiones pulmonares bilaterales sólidas y en vidrio esmerilado de forma irregulares. Una de las de mayor tamaño en controles previos ha disminuido de tamaño, de 5,7 cm se redujo a 4,9 cm . Otra de 6 cm no presenta variaciones. Si se realiza la comparación con la primera tomografía realizada en este servicio el 8.11.2010, se aprecia disminución de tamaño y de la densidad de la mayoría de las lesiones. No se observa derrame pleural No se observa adenopatías mediastínicas. Aorta y arteria pulmonar de calibre normal. Catéter de quimio terapia en pared torácica superior derecha, extremo distal a nivel de vena cava superior. No observo alteraciones pericárdicas.

Impresión diagnóstica:
Control de enfermedad neoplásica diseminada, con disminución de tamaño de la mayoría de las lesiones al comparar con primera tomografía de noviembre del 2010.